TOMOGRAFÍA COMPUTADA DE TÓRAX

HALLAZGOS:
Adecuado contraste de la arteria pulmonar y sus ramas. Dilatación y defectos de llene que comprometen ambas ramas lobares izquierdas, con extensión distal y las ramas para el lóbulo superior derecho y de los segmentos basales del lóbulo inferior derecho, compatibles con trombos. Tronco arterial pulmonar de calibre normal. Corazón de tamaño normal, no se observa derrame pericárdico. Aorta de calibre normal, con escasas calcificaciones parietales. No se observa derrame pleural ni adenopatías. Vía aérea principal permeable. No se observa focos de condensación ni nódulos pulmonares de morfología sospechosa. Esqueleto torácico sin lesiones de carácter agresivo.

IMPRESIÓN:
Tromboembolismo pulmonar lobar y segmentario bilateral de aspecto agudo, sin signos de sobrecarga ventricular derecha.